TC DE TÓRAX

Antecedentes Sepsis severa sin foco conocido. Hallazgos. Pulmones poco insuflados. Disminución de volumen del campo pulmonar izquierdo, con desviación ipsilateral del mediastino. Vía aérea central principal permeable. Engrosamiento bronquial y algunas secreciones en bronquios para el lóbulo inferior izquierdo y segmentarios. Focos de condensación en lóbulo superior izquierdo, língula e imágenes de condensación y relleno alveolar en segmentos basales del lóbulo inferior izquierdo. Leve derrame pleural izquierdo y laminar derecho. Pericardio sin derrame. Grandes vasos mediastínicos de calibre y trayecto conservados. Aorta torácica permeable, con ateromatosis mixta. Corazón de tamaño normal. Adenopatìas paratraqueales derechas, subcarinales e hiliares izquierdas de hasta 13 mm, posiblemente reactivas. Esqueleto torácico sin lesiones agresivas. Cambios degenerativos en columna dorsal. Glándula tiroides aumentada tamaño con extensión intratorácica, de aspecto heterogéneo y nódulos en su espesor. Nódulo mamario derecho de 8 mm. Pequeña hernia hiatal. Aparente engrosamiento difuso del esófago torácico, de aspecto edematoso.

IMPRESIÓN:
Focos de condensación y relleno alveolar en campo pulmonar izquierdo, de aspecto inflamatorio infeccioso. Se sugiere controlar su evolución. Leve derrame pleural izquierdo. Bocio multinodular intratorácico. Ateromatosis aórtica. Hernia hiatal.